Hallazgos:
Árbol traqueo bronquial principal permeable. Pequeñas bronquiectasias cilíndricas, periféricas, en el lóbulo medio, asociadas a un foco de retracción de la pleura posiblemente cicatricial. No observo masas ni nódulos pulmonares. No hay derrame pleural. No observo adenopatías mediastínicas. Corazón y grandes vasos de características normales. Esófago torácico sin alteraciones significativas.

Impresión:
Finas bronquiectasias en el lóbulo medio. Leve ateromatosis de la aorta torácica.